TC de tórax
Hallazgos: Árbol traqueo bronquial principal permeable. Traqueocele posterolateral derecho, sin signos de complicación. Pulmones adecuadamente insuflados. Persisten de significativa de menor cuantía tenues opacidades parcheadas en vidrio esmerilado en la periferia y algunas nuevas escasas peribroncovasculares en ambos campos pulmonares, con cierto predominio a derecha y en lóbulos inferiores. Nódulos pulmonares de hasta 6 mm, algunos subpleurales, otros poligonales o bien con patrón de calcificación benignos. El mayor en el segmento anterior del lóbulo superior derecho (imagen 92), sin cambios significativos. Finas bandas atelectásicas basales izquierdas. Superficies pleurales y pericardio sin alteraciones. Corazón de tamaño normal. Grandes vasos mediastínicos de trayecto y calibre normales. No se observan linfonodos mediastínicos mayores de 10mm. Pequeña hernia hiatal. No se observan lesiones óseas traumáticas ni destructivas.
Impresión: Resolución casi completa de las opacidades pulmonares bilaterales, persistiendo tenues imágenes en vidrio esmerilado posiblemente en etapa de resolución. Pequeña hernia hiatal. Nódulos pulmonares, estables.